Informe de TC de tórax

Hallazgos:
Se logra adecuado contraste a nivel de arteria pulmonar y ramas segmentarias. No se observan defectos de llene sugerentes de trombos. Arteria pulmonar a nivel de la bifurcación de calibre normal. Cámaras cardiacas de tamaño normal, sin desviación de septo y con relación VD/VI menor a 1. Grandes vasos mediastínicos de trayecto y calibre normal. Placas ateromatosas calcificadas aorticas. Árbol tráqueo-bronquial principal permeable. Múltiples focos de condensación y en vidrio esmerilados bilaterales de predominio periférico algunos asociado a bronquiolectasias por tracción. No se observa derrame pleural. Numerosas adenopatías paratrauqueales derechas superiores e inferiores, subcarinales y subaorticas de hasta 14 mm.

Impresión:
Examen negativo para tromboembolismo pulmonar. Múltiples focos de condensación y en vidrio esmerilado bilaterales de predominio periférico algunos asociado a bronquiolectasias por tracción. Considerar etiología inflamatoria-infecciosa. Adenopatías mediastinicas.